Tomografía computada de tórax
Hallazgos: Árbol tráqueo-bronquial principal permeable. Grandes vasos mediastínicos de trayecto y calibre normal. Pulmones bien insuflados, sin sombras de condensación ni nódulos. No se observa derrame pleural. No se observa linfonodos mediastínicos aumentados de tamaño. Corazón de tamaño normal. En el hemiabdomen superior se identifican signos de daño hepático crónico asociado a múltiples lesión focales hepáticas. Imagen lítica con bordes escleróticos en cabeza del húmero izquierdo, de aspecto no agresivo.
Impresión: Examen sin hallazgos sugerentes de extensión torácica de su enfermedad de base.